Tomografía computada de tórax
Hallazgos: Tráquea y bronquios principales permeables. Se observa un patrón micronodular de distribución difusa pero varios de ellos en localización subpleural y perifisural. Se observan algunas áreas de retículo asociadas a bronquioloectasias en ambos lóbulos inferiores, en sus segmentos basales y língula. No se observa derrame pleural ni neumotórax. Corazón de tamaño normal. Grandes vasos mediastínicos de calibre y configuración normales. Calcificación parietal aórtica y del anillo valvular aórtico. Linfonodos mediastínicas aortopulmonares y paratraqueales discretamente aumentados de tamaño.
Impresión diagnóstica: Patrón micronodular de distribución difusa, con algunos atributos sugerentes de distribución perilinfática. Considerar la posibilidad de Sarcoidosis por la asociación con adenopatías mediastínicas.